Tomografía computada de tórax

Hallazgos:
Árbol traqueo bronquial principal permeable. No se observan imágenes de condensación. Nodulo solido poligonal de 7 mm en el lóbulo superior derecho, adosado a la cisura menor, con aspecto de linfonodo intrapulmonar. Superficies pleurales y pericardio sin alteraciones. Corazón de tamaño normal. Calcificaciones parietales en aorta, tronco supraaórticos y coronarias. Grandes vasos mediastínicos son de calibre y trayecto conservado. Pequeños linfonodos mediastínicos paratraqueales, prevasculares y aortopulmonares de hasta 5 mm. No se observan lesiones óseas destructivas en esqueleto torácico.

Impresión:
Examen sin evidencia de diseminación intratorácica de su patología de base. Ateromatosis cálcica aortocoronaria.